TC de tórax

Hallazgos:
Examen técnicamente adecuado, con buena opacificación de la arteria pulmonar y sus ramas. No se observan defectos de llene en el árbol arterial pulmonar compatibles con trombos. Tronco de la arteria pulmonar de 27 mm de diámetro. Cámaras cardiacas de tamaño conservado, con relación VD/VI < 1. Como variante anatómica, la arteria carótida común izquierda se origina del tronco braquiocefálico. Linfonodos mediastínicos paratraqueales levemente aumentados de tamaño. Engrosamiento pleural basal derecho en la superficie diafragmática, con calcificaciones, de aspecto secuelar. No se observa derrame. Atelectasia de aspecto crónico en el segmento basal anterior y basal lateral del lóbulo inferior derecho, adyacente al engrosamiento pleural previamente descrito. Pericardio sin alteraciones. Árbol traqueo-bronquial principal permeable. No se observan focos de condensación ni nódulos sospechosos. Pequeña hernia hiatal por deslizamiento. Cambios degenerativos multisegmentarios de la columna torácica y ambas articulaciones glenohumerales. No identifico imágenes infiltrativas en el esqueleto torácico.

Impresión diagnóstica:
Examen sin evidencias de tromboembolismo pulmonar. Engrosamiento pleural derecho de aspecto secuelar. Atelectasia crónica basal derecha. Pequeña hernia hiatal.